TC de tórax
Hallazgos: Vía aérea principal permeable. No se observa condensaciones. Nódulos pulmonares bilaterales sólidos de distribución aleatoria (al menos 8), de hasta 7 mm. No se observa derrame pleural. Grandes vasos mediastínicos permeables y de calibre normal. Corazón de tamaño normal. Calcificaciones coronarias. No se observa derrame pericárdico. Linfonodos hiliares y mediastínicos normales. El ensanchamiento mediastínico superior derecho de la radiografía de tórax corresponde a lipomatosis mediastínica. Disminución difusa de la densidad hepática. No se observa lesiones óseas infiltrativas.
Impresión diagnóstica: Nódulos pulmonares bilaterales de naturaleza indeterminada. Ateromatosis coronaria. Esteatosis hepática difusa.